TC DE TÓRAX
HALLAZGOS: Examen técnicamente limitado por artefactos de movimiento. Contraste adecuado de la arteria pulmonar y sus ramas. No se observa defectos de llene sugerentes de trombo. Dilatación del tronco de la arteria pulmonar (39 mm). Dilatación de camaras cardíacas derechas. Derrame pericárdico laminar. Derrame pleural derecho de moderada cuantía. Foco de condensación periférico en segmentos basales del lóbulo inferior derecho.
IMPRESIÓN DIAGNÓSTICA: Signos de hipertensión pulmonar. Sin evidencias de tromboembolia pulmonar. Derrame pleural y foco de condensación basal derecho.